TOMOGRAFÍA COMPUTADA DE TÓRAX

HALLAZGOS:
Acentuado artefacto por movimiento respiratorio. Vía aérea principal permeable. No se observa focos de condensación ni nódulos pulmonares de carácter sospechoso. No se observa derrame pleural. Grandes vasos mediastínicos permeables y de calibre conservado. Placas de ateroma calcificadas parietales aórticas. Corazón con leve aumento de tamaño de la aurícula izquierda. No se observa derrame pericárdico. No se identifica adenopatías. Catéter yugular derecho con extremo distal en vena cava superior. Esqueleto torácico sin lesiones infiltrativas. Cambios degenerativos en columna vertebral y acentuada hipercifosis dorsal. Cálculo calcificado en el lumen vesicular. Quiste renal cortical derecho de 18 mm.

IMPRESIÓN DIAGNÓSTICA:
Ateromatosis aórtica. Colelitiasis.